TC de tórax
Descripción de hallazgos: Árbol traqueo-bronquial principal permeable. Se ha instalado una traqueostomía con extremo distal bien situado. No se observan imágenes de condensación. En este control han aparecido numerosos nódulos sólidos, redondeados, bien definidos, de hasta 23 mm en este último ubicado en el lóbulo inferior derecho. Atelectasias subsegmentarias del lóbulo medio y de los segmentos basales de lóbulos inferiores mayores a derecha. Superficie pleural y pericardio sin alteraciones. Corazón de tamaño normal. Grandes vasos mediastínicos de calibre y trayecto conservados. Adenopatías hiliares bilaterales de hasta 15 mm en su eje menor a derecha. No se observa lesiones óseas infiltrativas ni destructivas. Sexto arco costal izquierdo bífido. En los segmentos visibles del abdomen también se identifica aparición de lesiones hepáticas hipodensas que al contexto pueden corresponder a metástasis.
Impresión: Han aparecido incontables nódulos pulmonares bilaterales difusos, compatibles con implantes secundarios. Adenopatías hiliares bilaterales. Aparición de lesiones focales hepáticas hipodensas que dado el contexto puede corresponder a metástasis. Se ha instalado traqueostomía con extremo distal bien situado.